Informe de TC de tórax

Hallazgos:
Examen limitado por artefacto de movimiento respiratorio. En éstas condiciones: Adecuada opacificación de la arteria pulmonar y sus ramas con 360 UH de atenuación en el tronco de la arteria pulmonar. Defecto de llene parcial excéntrico en la rama lobar de la arteria pulmonar izquierda para el lóbulo inferior, con repermeabilización distal a nivel segmentario, de aspecto no reciente. No se identifican defectos de llene central hasta nivel segmentario bilateral sugerentes de trombos agudos. Tronco de la arteria pulmonar aumentado de calibre, mide 46 mm. Destaca dilatación de arterias pulmonares en ramas lobares y segmentarias bilaterales, en contexto de hipertensión pulmonar. Cardiomegalia global a expensas de ventriculo derecho con signos de sobrecarga cardíaca, caracterizados por inversión de la relación VD/VI < 1, y reflujo de contraste hacia la vena cava y venas suprahepáticas. Ateromatosis cálcica aórtica. Tráquea y bronquios principales permeables. Imágenes de vidrio esmerilado bilaterales mas acentuadas en el ápice izquierdo donde se asocian a engrosamiento septal liso e imágenes de relleno alveolar de aspecto inflamatorio - Infeccioso. Atelectasia redonda en relación a la cisura mayor izquierda . derrame pleural laminar izquierdo. Adenopatías mediastínicas bilaterales de hasta 11 mm de ventana aortopulmonar. Esqueleto torácico sin lesiones traumáticas ni infiltrativas evidentes. Severa espondilosis dorsal.

Impresión:
Defectos de llene central parcial excéntrico de aspecto no reciente en la rama lobar de la arteria pulmonar izquierda por el lóbulo inferior, con repermeabilización distal a nivel segmentario. Hipertensión pulmonar. Signos de congestión pulmonar. Cardiomegalia global con signos de sobrecarga ventricular derecha. Opacidades de relleno alveolar en el segmento apicoposterior del lóbulo superior izquierdo y de aspecto inflamatorio - Infeccioso. Ateromatosis cálcica aórtica. Derrame pleural laminar izquierdo. Adenopatías mediastínicas, según lo descrito.